INFORME DE TC DE TÓRAX

DESCRIPCIÓN DE HALLAZGOS:
Vía aérea principal permeable. No se observan imágenes de condensación ni derrame pleural. No se observan nódulos mayores a 4 mm. Superficies pleurales y pericárdica sin alteraciones. Corazón de tamaño normal. Grandes vasos mediastínicos de trayecto y calibre normal. El tronco de la arteria pulmonar mide 24 mm. y la aorta ascendente mide 28 mm. No se observan linfonodos mediastinos aumentados de tamaño. Esqueleto torácico sin lesiones óseas destructivas. LInfonodos cervicales izquierdos levemente aumentados de tamaño, miden hasta7 mm.

IMPRESIÓN:
Examen sin evidencias de manifestaciones pulmonares de su enfermedad de base.